TC de tórax

Hallazgos:
Vía aérea principal permeable. Bronquiectasias quísticas y cilíndricas en lóbulo inferior izquierdo y en la língula. No se observa focos de condensación. Atelectasias lineales bibasales y en el lóbulo superior derecho, mayores que en examen previo. Han aparecido pequeños focos nodulares de relleno alveolar y en vidrio esmerilado peribroncovasculares en la língula y lóbulo inferior izquierdo. Mínimo derrame pleural derecho. Neumotórax derecho laminar. Grandes vasos mediastínicos permeables y de calibre conservado. Corazón de tamaño normal. No se observa derrame pericárdico. Linfonodos cervicales inferiores y axilares bilaterales levemente aumentados de tamaño hasta 15 mm a izquierda. Algunos linfonodos mediastínicos e hiliares no mayores de 10 mm. Escasas burbujas de gas en el mediastino anterior. Tubo pleural derecho con extremo distal en la región anterosuperior del lóbulo superior derecho. Fracturas costales derechas con signos de consolidación en evolución. Fractura escapular derecha impactada. Leve aumento de grosor del plano cutáneo del tórax anterior, con finas imágenes lineales hiperdensas, inespecíficas.

Impresión:
Neumotórax y derrame pleural laminares a derecha. Atelectasias bilaterales. Pequeños focos en vidrio esmerilado pulmonares izquierdos, que pueden ser de origen inflamatorio o secundarias a contusión pulmonar. Fracturas costales derechas y fractura escapular derecha. Pequeñas adenopatías cervicales inferiores y axilares bilaterales, inespecíficas Bronquiectasias basales izquierdas.